Tomografía computada de tórax
Hallazgos: Árbol tráqueo bronquial permeable. Disminución global de volumen pulmonar, asociado a compromiso difuso de patron reticular fino, de predominio basal y posterior bilateral, asociado bronquiectasias por tracción, hallazgos sugerentes de fibrosis pulmonar. Áreas bibasales de panalización Se observan dos focos de engrosamiento pleural en relación al lóbulo medio de base de 14 y 6 mm. Corazón de tamaño conservado. Tronco de la arteria pulmonar presenta un calibre de 32 mm, sin identificarse defectos de llene a este nivel ni a nivel de las ramas principales. Aorta de trayecto y calibre habitual. Con placas de ateroma cálcico extensas. Calcificaciones coronarias. Numerosos linfonodos mediastínicos, no mayores a 10 mm.
Impresión: Hallazgos compatibles con enfermedad pulmonar difusa, con patrón de UIP. Signos de hipertensión pulmonar. Ateromatosis cálcica aortica y coronaria.